HALLAZGOS:
Arbol traqueobronquial principal permeable. Corazón de tamaño normal. No se identifica derrame pericárdico. Aorta y ramas supraaórticas principales permeables, de calibre conservado. No se identifican adenopatías mediastínicas. Engrosamiento pleural asociado a imágenes retráctiles y nodulares subpleurales izquierdas. Nodulos cisurales bilaterales. Nódulo en el lóbulo superior izquierdo de 4 mm. Imágenes nodulares sólidas peqeuñas menor de 6 mm y en vidrio esmerilado en el pulmón derecho. Bandas atelectásicas subsegmentarias bibasales. No observo derrame pleural ni neumotórax. Múltiples lesiones de sustitución hepáticas y esplénicas hipervasculares. Nódulos mixtos tiroideos el mayor de los cuales mide 3,4 cm en el lóbulo tiroideo izquierdo. Nódulo calcificado en la mama derecha que mide 2 cm de diámetro. Signos de mastectomía izquierda. Lesión lítica costal izquierda del 7 arco, levemente expansiva.

IMPRESIÓN:
Signos de neumonitis actínica en el lóbulo superior izquierdo. Nódulos tiroideos bilaterales que pueden corresponder a metástasis. Nódulos pulmonares bilaterales pequeños de aspecto indeterminado. Nódulos subpleurales izquierdos que podrían corresponder a implantes pleurales. Lesión lítica costal izquierda de aspecto metastásico.